INFORME DE TC DE TÓRAX
DESCRIPCIÓN DE HALLAZGOS: Examen técnicamente adecuado, con buena opacificación de la arteria pulmonar y sus ramas. Se observa un pequeño defecto de llene a nivel de ramas segmentarias hacia los segmentos posteriores del lóbulo inferior izquierdo Tronco de la arteria pulmonar de 26 mm de diámetro. Cámaras cardiacas de tamaño conservado, con relación VD/VI < 1. Grandes vasos mediastínicos con diámetro respetado. Placas de ateroma calcificadas en desde al arco aórtico hacia distal. Como variante anatómica se observa una arteria subclavia derecha aberrante. Leve prominencia de arterias bronquiales. No se observan linfonodos mediastínicos aumentados de tamaño. Superficies pleurales y pericardio sin alteraciones. Tráquea y bronquios principales permeables. Se observa disminución de volumen de los lóbulos inferiores, asociado a bronquiectasias algunas de ellas con contenido mucoso y focos de condensación bibasales. Se observa patrón parenquimatoso en mosaico que puede estar en contexto de atrapamiento aéreo.
IMPRESIÓN: Tromboembolismo pulmonar segmentario basal izquierdo. Bronquiectasias bibasales, asociado a signos de atrapamiento aéreo. Ateromatosis calcica aortica.